TC de tórax

Hallazgos:
Árbol traqueo-bronquial principal permeable. Similar tamaño y extensión de los quistes múltiples de pared fina, de predominio basal bilateral, asociados a algunas bronquiectasias por tracción. También similar el vidrio esmerilado bilateral. Áreas de mosaico en lóbulos superiores, que se acentúa en espiración. Nódulos calcificados bilaterales sin cambios, el mayor de 22 mm en el segmento basal posterior del LID. Ha aparecido ocupación parcial de un quiste con contenido mucoso en el segmento medial del LM. Persisten los nódulos intraquísticos no calcificados en el aspecto declive de los segmentos basales posteriores de los lóbulos inferiores (imagen 245 y 250). Superficie pleural sin alteraciones. Cambios postquirúrgicos de esófago-entero anastomosis. Corazón y grandes vasos mediastínicos sin alteraciones. Linfonodos mediastínicos de tamaño conservado. No se observa lesiones óseas traumáticas ni destructivas. Catéter con reservorio en el hemitórax superior izquierdo con extremo ubicado en vena cava superior.

Impresión:
Estabilidad de la enfermedad pulmonar difusa con nódulos y quistes. Nódulos intraquísticos en lóbulos inferiores compatibles con micetomas. Aparición de contenido mucoso en quistes del lóbulo medio, pudiera ser de origen inflamatorio.